TC de tórax

Hallazgos:
Se obtuvo buena representación del tronco y las ramas de la arteria pulmonar. No se observan defectos de llenado sugerentes de trombos. Calibre del tronco de la arteria pulmonar alcanza 2,7 cm. Aorta ascendente de 26 mm y la descendente de 20mm. La relación entre el diámetro del ventrículo derecho y el ventrículo izquierdo es de 1. Moderado derrame pericardico. Leve derrame pleural bilateral. A nivel del parénquima pulmonar se observan focos de condensación bibasales, mayor a derecha. El calibre de las arterias bronquiales se encuentra dentro de lo normal. No se observan linfonodos mediastínicos aumentados de tamaño. Secreciones en la traquea.

Impresión diagnóstica:
Examen negativo para TEP. Condensaciones bibasales. Leve derrame pleural. Moderado derrame pericárdico.